INFORME DE TC DE TÓRAX

HALLAZGOS:
Árbol traqueobronquial principal permeable. Trazas de enfisema en lóbulos superiores. Bandas atelectásicas en LID y língula. Nódulo sólido de 9 mm (imagen 221) adosado a pleura diafragmática del LID, otro de 3 mm (imagen 216) en LII y uno de 2 mm en segmento anterior de LSI (imagen 128), todos sin cambios desde 2018. No han aparecido nuevos nódulos. Superficies pleurales y mediastínicas sin alteraciones. Corazón de tamaño normal, calcificaciones en plano valvular aórtico sin cambios. Grandes vasos mediastínicos de trayecto y calibres normales. Ateromatosis aórtica y en porciones visibles de troncos supra aórticos. No se observan linfonodos hiliares ni mediastínicos aumentados de tamaño. Linfonodo hiliar derecho calcificado. Espondilosis dorsal, no se observan lesiones óseas de aspecto agresivo.

IMPRESIÓN:
Estabilidad de larga data de los nódulos pulmonares lo que les confiere un carácter benigno. Resto sin cambios significativos que consignar.